Hallazgos:
Árbol traqueo-bronquial principal permeable. Leve engrosamiento de las paredes bronquiales. Pulmones sin imágenes de condensación. Se observa patrón de atenuación en mosaico difuso, que se hace más evidente en los cortes espirativos y presenta disminución del calibre de los vasos en las áreas de menor atenuación. Persiste el nódulo en la cisura mayor derecha, mide 3 mm (imagen 135) y nódulo calcificado de 2 mm en el segmento anterior del LSD, benigno, (imagen 88), sin cambios. Grandes vasos mediastínicos de calibre y trayecto normales. Ateromatosis cálcica aórtica leve. Superficies pleurales y pericardio sin alteraciones. Corazón de tamaño normal. Grandes vasos mediastínicos de trayecto y calibre normales. Ateromatosis calcificada aórtica leve. No han aparecido nuevos linfonodos, los paratraqueales inferiores derechos, subcarinales, hiliares bilaterales y retrocrural previamente descritos, se mantienen sin cambios desde febrero de 2015. Esqueleto torácico sin lesiones traumáticas ni infiltrativas evidentes.

Impresión:
Signos de enfermedad de vía aérea pequeña. Linfonodos hiliares y mediastínicos sin cambios. Ateromatosis aórtica.